TC de tórax

Hallazgos:
Árbol tráqueo-bronquial principal permeable. La asimetría de densidad apical derecha impresiona dada por proliferaron ósea de la primera costocondral. Grandes vasos mediastínicos de trayecto y calibre normal. Calcificaciones parietales coronarias, arco aórtico y aorta descendente. Pulmones bien insuflados, sin sombras de condensación. Nódulos de 5mm en segmento superior de LID, de 2mm en segmento anterior de lóbulo superior derecho y de 2 mm en segmento anterior del LSI. Nódulos calcificados de 2 y 6 mm en segmentos basales posteriores de lóbulo inferior derecho e izquierdo respectivamente, y de 3mm en segmento anterior de lóbulo superior izquierdo, de aspecto benigno. Enfisema moderado paraseptal y centrolobulillar bilateral, de predominio en lóbulos superiores y segmentos superiores de lóbulos inferiores. No se observa derrame pleural. No se observa linfonodos mediastínicos aumentados de tamaño. Corazón de tamaño normal. En cortes abdominales altos se aprecia contenido vesicular marcadamente hipodenso , compatible con gas intra-calculos, e imágenes hipodensas bien delimitadas en hígado y riñón izquierdo que pueden corresponder a quistes.

Impresión diagnóstica:
Enfisema pulmonar moderado. Nódulos pulmonares de naturaleza indeterminada. Ateromatosis aórtica y coronaria Colelitiasis y posibles quistes hepáticos y en riñón izquierdo..